Tomografía computada de tórax
Hallazgos: La medición del calcio coronario es de 19 UA, que se ubica en el percentil 37 para la edad del paciente. Calcificaciones en la región sinusal aórtica, vasos supraaórticos, arco aórtico y en la aorta descendente. El tronco de la arteria pulmonar mide 27 mm. Parénquima pulmonar visible sin alteraciones significativas. No se observa derrame pericárdico.